TC DE TÓRAX
DESCRIPCIÓN DE HALLAZGOS: Árbol traqueo-bronquial principal permeable. Leve engrosamiento de las paredes bronquiales bibasales. Atelectasia completa del lóbulo inferior izquierdo. Trazas de enfisema centroacinar y paraseptal bilateral, de predominio en el lóbulo superior derecho. No se observan imágenes de condensación. Nódulo pulmonar sólido de 3 mm en el segmento apical del lóbulo superior derecho (imagen 51), asociado a otras pequeñas imágenes nodulares menores a 3 mm en el mismo segmento. Imagen nodular sólida de base pleural de 8 mm, en el segmento basal lateral del lóbulo inferior derecho (imagen 239). Superficies pleurales y pericardio sin alteraciones. No se observa derrame pleural ni pericárdico. Corazón de tamaño normal. Grandes vasos mediastínicos de trayecto y calibre normales. Ateromatosis cálcica del arco aórtico y aorta descendente. Adenopatías hiliares izquierda de hasta 12 mm. Esqueleto torácico sin lesiones traumáticas ni infiltrativas evidentes. Dos nódulos tiroideos derechos, el de mayor tamaño mide 10 mm, con calcificaciones gruesas en su centro. Nódulo tiroideo izquierdo de 8 mm.
IMPRESIÓN DIAGNÓSTICA: Atelectasia completa del lóbulo inferior izquierdo. Pequeños nódulos pulmonares derechos, de naturaleza indeterminada. Adenopatías hiliares izquierdas. Trazas de enfisema centroacinar y paraseptal. Nódulos tiroideos bilaterales, de sugiere estudio dirigido. Ateromatosis cálcica aórtica.